INFORME DE TC DE TÓRAX

DESCRIPCIÓN DE HALLAZGOS:
Árbol traqueobronquial principal permeable. Pequeñas engrosamientos pleuropulmonares en ambos lóbulos superiores y segmentos superiores de los lóbulos inferiores , asociados a algunas bronquiolectasias por tracción, de aspecto residual. Leve enfisema paraseptal. No se observan imágenes de condensación ni nódulos sospechosos. Pericardio sin alteraciones. Corazón de tamaño normal. Grandes vasos mediastínicos de trayecto y calibre normales. No se observan linfonodos mediastínicos aumentados de tamaño. Nódulo tiroideo derecho de 17mm. Cambios postquirúrgicos en mama derecha. Esqueleto torácico sin lesiones traumáticas ni infiltrativas evidentes. Cambios degenerativos en columna dorsal.

IMPRESIÓN DIAGNÓSTICA:
Opacidades pleuropulmonares de predominio en lobulos superiores asociado a signos de fibrosis (bronquiolectasias por tracción) ¿fibroelastosis pleuropulmonar?. Leve enfisema pulmonar. Nódulo tiroideo derecho.